Tomografía computada de tórax

Hallazgos:
Árbol tráqueo-bronquial principal permeable Pulmones bien insuflados, sin imágenes de condensación ni nódulos. Enfisema de predominio centrolobulillar, con algunas zonas de compromiso paraseptal. No se observa derrame pleural. No se observa linfonodos mediastínicos aumentados de tamaño. Corazón de tamaño normal. Grandes vasos mediastínicos de trayecto y calibre normal.

Impresión:
Enfisema de predominio centrolobulillar.